Descripción de hallazgos: Árbol traqueo bronquial principal permeable. No se observan imágenes de condensación. Los dos nódulos calcificados de aspecto benigno, ubicados en el pulmón derecho ,descritos en examen anterior no presentan cambios (imágenes 39 y 68). No se observa aparición de nódulos sospechosos. Atelectasias subsegmentarias en lóbulo medio y língula. Engrosamiento pleural liso con imágenes hiperdensas en su espesor, secundarios a pleurodesis, sin cambios respectos a examen anterior. Pericardio sin alteraciones. Corazón de tamaño normal. Grandes vasos mediastínicos de trayecto y calibre normales. Calcificación parietal de arco aórtico y aorta descendente Las adenopatías cervicales inferiores, mediastinicas, subcarinales e hiliares descritas en examen previo, han disminuido significativamente de tamaño. P ej. la adenopatía subcarinal mide 5 mm en este examen, en el anterior media 14 mm. Una adenopatía cervical derecha de 25 mm, mide 9 mm en este control. Esqueleto torácico sin lesiones traumáticas ni infiltrativas evidentes. Ancla en el húmero derecho. Nódulo tiroideo hipodenso izquierdo.
Impresión: Disminución significativa de tamaño de las adenopatías visualizadas en estudio anterior. Ateromatosis aórtica.